Informe de TC de tórax
Hallazgos: Examen técnicamente adecuado, con buena opacificación de la arteria pulmonar y sus ramas. No se observan defectos de llene en el árbol arterial pulmonar compatibles con trombos. Tronco de la arteria pulmonar de 26 mm de diámetro. Cámaras cardiacas de tamaño conservado, con relación VD/VI < 1. Grandes vasos mediastínicos de calibre normal. Origen común del tronco arterial braquiocefálico y arteria carótida común izquierda. No se observan linfonodos mediastínicos aumentados de tamaño. Moderado derrame pleural bilateral, asociado a atelectasias pasivas de ambos lóbulos inferiores. Árbol traqueo-bronquial principal permeable, con escasas mucosidades traqueales en situación declive. No se identifican imágenes de condensación ni nódulos. Esqueleto torácico sin lesiones traumáticas ni infiltrativas evidentes. Al menos dos nódulos en lóbulo tiroideo derecho, el mayor de 8 mm. catéter subclavio derecho con trombosis pericateter y extension parcial a yugular interna derecha.
Impresión: Examen sin evidencias de tromboembolismo pulmonar. Moderado derrame pleural bilateral, asociado a atelectasias pasivas de ambos lóbulos inferiores. Nódulos tiroideos derechos, que sugieren evaluar dirigidamente con ecografía. catéter subclavio derecho con trombosis pericateter y extension parcial a yugular interna derecha.